INFORME DE TC DE TÓRAX

HALLAZGOS:
Árbol tráqueo-bronquial principal permeable. Grandes vasos mediastínicos de trayecto y calibre normal. Calcificaciones parietales aorticas. Enfisema centrolobulillar bilateral difuso, con predominio apical, engrosamiento septal interlobilillar liso, y aumento difuso de la densidad del parenquima en vidrio esmerilado de predominio en lóbulos superiores. Nódulo en vidrio esmerilado en el segmento apical del LSD 7 mm. Mínimos derrame y edema del plano pleural. Linfonodo paratraqueal superior y paratraqueal inferior derecho aumentados de tamaño, de 10 y 11 mm, respectivamente. Corazón levemente aumentado de tamaño.

IMPRESIÓN:
Enfisema pulmonar, asociado a signos de edema insterticial, adenopatías mediastínicas en este contexto. Nódulo pulmonar subsólido. Cardiomegalia